TC DE TÓRAX
HALLAZGOS: Árbol traqueo-bronquial principal permeable. Algunas bronquiectasias cilíndricas en lóbulo superior izquierdo y lóbulos inferiores. Pulmones sin imágenes de condensación ni nódulos sospechosos. Retículo subpleural bilateral asociado a bronquielectasias por tracción, con discreto predominio en bases, mayor a derecha. No se observa panalización. Superficies pleurales y pericardio sin alteraciones. Corazón de tamaño normal. Grandes vasos mediastínicos de trayecto y calibre normales. Pequeña calcificación mediastínica anterior paracardíaca izquierda, inespecífica. No se observa linfonodos mediastínicos aumentados de tamaño. Esqueleto torácico sin lesiones. Leve aumento de volumen de las partes blandas adyacentes a la articulación esternoclavicular derecha. Hernias diafragmáticas posteriores con contenido adiposo. Nefrolitiasis bilateral no obstructiva.
IMPRESIÓN: Bronquiectasias bibasales y enfermedad intersticial pulmonar difusa, con algunos elementos de fibrosis, posiblemente en contexto de enfermedad de base.